TOMOGRAFÍA COMPUTADA DE TÓRAX

HALLAZGOS:
Tráquea y bronquios principales permeables, con engrosamiento bronquial difuso. Múltiples focos de condensación parenquimatosa, nódulos y áreas de opacidades en vidrio esmerilado bilaterales, de predominio en el segmento superior del lóbulo inferior izquierdo. Algunas de las opacidades en vidrio esmerilado presentan pequeñas imágenes quísticas. Atelectasias subsegmentarias bilaterales. No se aprecia derrame pleural ni pericárdico. Corazón de tamaño normal. El tronco de la arteria pulmonar mide 30 mm de diámetro, con aumento de calibre de sus ramas lobares y segmentarias. Restantes grandes vasos mediastínicos de calibre normal. Linfonodos axilares y mediastínicos prominentes, con aumento de atenuación del tejido adiposo circundante. Esqueleto torácico sin lesiones óseas destructivas. Leve esplenomegalia.

IMPRESIÓN DIAGNÓSTICA:
Múltiples focos de condensación parenquimatosa, nódulos y opacidades en vidrio esmerilado bilaterales de predominio a izquierda que impresionan de origen inflamatorio-Infeccioso como primera posibilidad diagnóstica. Aumento de calibre del tronco de la arteria pulmonar y sus ramas principales, que puede estar en contexto de hipertensión pulmonar. Leve esplenomegalia.